INFORME DE TC DE TÓRAX
DESCRIPCIÓN DE HALLAZGOS: Árbol traqueo-bronquial principal permeable. Pulmones poco insuflados. Condensación atelectásica del lóbulo inferior izquierdo, asociada a extenso derrame pleural con bordes convexos y áreas de mayor densidad que impresionan tabiques. Leve derrame pleural derecho, no tabicado, con atelectasia pasiva de los segmentos basales. Corazón de tamaño normal. Pericardio sin alteraciones. Grandes vasos mediastínicos de trayecto y calibre normales. Ateromatosis parcialmente calcificada. Destaca placa irregular en arco aórtico distal, sin cambios. Numerosos linfonodos mediastínicos, menores a 10 mm, estables. Estabilidad de los ganglios del espacio epipericárdico izquierdo. Esqueleto torácico sin lesiones traumáticas ni infiltrativas evidentes.
IMPRESIÓN: Extenso derrame pleural izquierdo tabicado. Condensación atelectásica del lóbulo inferior izquierdo. Leve derrame pleural derecho.